Tomografía computada de tórax

Hallazgos:
Examen limitado por artefactos de movimiento. Árbol traqueo-bronquial principal permeable. Atelectasias bibasales subsegmentarias. Opacidades de relleno alveolar y vidrio esmerilado de predominio peribroncovascular, en ambos lóbulos inferiores y lóbulo medio, algunas de ellas más confluentes. Leve mayor grosor del insterticio interlobulillar. Quiste de 7 mm en el segmento apicoposterior del LSI Leve derrame pleural derecho, sin signos de loculación. No se observa derrame pleural a izquierda. Moderado derrame pericardico. Corazón aumentado de tamaño en forma global, sin deformidad de cavidades. Placas calcificadas coronarias. Grandes vasos mediastínicos de trayecto normales. El tronco de la arteria pulmonar mide hasta 31 mm. Ateromatosis calcificada de la aorta y vasos supraaórticos. No se observan linfonodos mediastínicos mayores de 10 mm. Lesión redondeada, parcialmente visible, del riñón izquierdo, de aspecto quístico, no caracterizable en este estudio. Acuñamiento anterior del cuerpo vertebral de L1.

Impresión:
Opacidades alveolares en ambos pulmones, compatible con un compromiso infeccioso. Cardiomegalia, derrame pericardico moderado. Leve dilatación del tronco de la arteria pulmonar. Signos de congestión pulmonar. Derrame pleural derecho, leve. Ateromatosis coronaria, aortica y de vasos supraaórticos. Acuñamiento vertebral de L1.